Informe de TC de tórax

Descripción de hallazgos:
Vía aérea principal permeable. Atelectasia de los segmentos basales del lóbulo inferior izquierdo. Patrón reticular pulmonar bilateral periférico de predominio basal, con algunas bronquiolectasias por tracción y opacidades en vidrio esmerilado, sin panalización. No se identifica nódulos de carácter sospechoso. Derrame pleural laminar derecho y moderado a izquierda, este último con densidad de agua, sin realce, lóculos o engrosamiento significativo de la pleura, ocupa parte de la cisura mayor. Grandes vasos mediastínicos permeables y de calibre conservado. Placas de ateroma scasas parietales aórticas. Prótesis valvular y de raíz aórtica. Elongación de los troncos supraaórticos a la derecha. Corazón de tamaño normal, no se observa trombos intracavitarios. Extensas calcificaciones coronarias y signos de cirugía de revascularización miocárdica. Leve derrame pericárdico, menor que en tomografía previa, sin realce ni engrosamiento del pericardio. Linfonodos subaórticos y subcarinales aumentados de tamaño hasta 14 mm. No se observa lesiones óseas infiltrativas. Disminución de altura de cuerpos vertebrales cervicales inferiores. Alambres de esternotomía continuos, los segmentos óseos distales del cuerpo esternal están mal alineados, pero no dehiscentes. Aumento de la densidad del tejido adiposo del mediastino anterior y de las partes blandas de la pared torácica de la línea media, concordante con cambios postquirúrgicos. No se observa colecciones mediastínicas. Nódulo calcificado tiroideo izquierdo.

Impresión diagnóstica:
Moderado derrame pleural izquierdo, sin signos de organización. Atelectasia del lóbulo inferior izquierdo. Leve derrame pericárdico. Signos de enfermedad pulmonar difusa con elementos de fibrosis, con patrón de posible UIP. Adenopatías mediastínicas. Ateromatosis aortocoronaria, con signos de revascularización miocárdica. Nódulo tiroideo izquierdo.